Hallazgos: Se han retirado el tubo traqueal, el drenaje pleural y las vías venosas centrales. Se ha instalado un pigtail cuyo extremo distal se encuentra el espacio pleural basal posterior derecho. Vía aérea principal permeable. Leve mayor expansión del lóbulo inferior derecho, persistiendo bandas atelectásicas subsegmentarias, engrosamiento de los septos y algunas imágenes de relleno alveolar. Derrame pleural derecho leve con signos de loculación, que si bien ha disminuido de cuantía, persistien un lóculo intracisural y otros pequeños paramediastínico y paravertebral. Mínimo derrame laminar izquierdo y bandas atelectásicas subsegmentarias basales ipsilaterales. Las opacidades mal delimitadas en vidrio esmerilado que predominaban en lóbulos superiores prácticamente se han resuelto. Resolución del neumotórax derecho. Corazón de tamaño conservado. Pericardio sin alteraciones. No se identifican linfonodos mediastínicos mayores de 10mm. Sonda enteral cursando por esófago torácico.
Impresión: Disminución del derrame pleural derecho, persistiendo algunas imágenes de loculación. Derrame pleural laminar izquierdo. Se ha resuelto el neumotórax y las opacidades en vidrio esmerilado.